INFORME DE TC DE TÓRAX
HALLAZGOS: Árbol traqueo-bronquial principal permeable. Tenues opacidades parchadas en vidrio esmerilado mayoritariamente en el segmento posterior del LSD y escasamente en los segmentos anterior y posteroapical del LSI. Superficies pleurales y pericardio sin alteraciones. Corazón de tamaño normal. Tronco principal de la arteria pulmonar mide hasta 31 mm con un índice Ao/pulmonar > 1. No se observan linfonodos mediastínicos aumentados de tamaño. Esqueleto torácico sin lesiones traumáticas ni infiltrativas evidentes.
IMPRESIÓN: Tenues opacidades parchadas en vidrio esmerilado bilaterales posiblemente de naturaleza inflamatoria-infecciosa. Aumento de calibre del tronco principal de la arteria pulmonar.